Informe de TC de tórax
Hallazgos: Árbol traqueo-bronquial principal permeable. Pulmones adecuadamente insuflados, sin imágenes de condensación ni nódulos sospechosos. Superficies pleurales y pericardio sin alteraciones. Corazón de tamaño normal. Grandes vasos mediastínicos de trayecto y calibre normales. En el aspecto posterior de la clavícula derecha y adyacente al músculo esternocleidomastoideo, se observa una masa ovoidea con densidad de tejido adiposo homogénea de bordes bien definidos, que no infiltra estructuras vecinas, mide 60 x 22 x 49 mm. No se observa linfonodos mediastínicos aumentados de tamaño. Tejido tímico en mediastino anterior, posiblemente por hiperplasia. Esqueleto torácico sin lesiones traumáticas ni destructivas.
Impresión: Masa retroclavicular derecha de estirpe lipomatosa, posiblemente lipoma.